TC de tórax
Antecedentes clínicos: Neoplasia de ovario. Control.
Hallazgos: Vía aérea permeable. Parénquima sin focos de condensación ni nódulos sospechosos. Pleura normal. Aorta de trayecto y calibre conservado. Arteria pulmonar de calibre normal. Corazón normal. Linfonodos hiliares y mediastínicos sin alteraciones. Esófago de grosor conservado. Estructura ósea sin lesiones.
Impresión: Examen sin evidencia de diseminación en el tórax.